Hallazgos: Adecuado contraste de arteria pulmonar y ramas principales. Diltación y defectos de llene en ramas subsegmentarias anterior y posterior del lóbulo superior derecho y ramas segmentarias y subsegmentarias basales posterior y lateral del lóbulo inferior derecho compatibles con trombos. Tronco de la arteria pulmonar de calibre normal. Corazón de tamaño conservado con una relación VD- VI menor a 1. Aorta torácica de calibre normal. Linfonodos mediastínicos de tamaño normal. Vía aérea principal permeable. Imagen aérea de aproximadamente 16 mm en su eje mayor paratraqueal superior derecha. Atelectasias subsegmentarias en lóbulos inferiores y pequeño foco de relleno alveolar de base pleural en segmento basal posterior del lóbulo inferior derecho. No se observa derrame pleural ni neumotórax.
Impresión: Tromboembolismo pulmonar segmentario y subsegmentario derecho sin signos de sobrecarga ventricular. Pequeño foco de condensación periférico basal derecho que pudiera corresponder a infarto - hemorragia pulmonar.